Tomografía computada de tórax

Descripción de hallazgos:
Árbol traqueo-bronquial principal permeable. Pulmones adecuadamente insuflados. En el segmento anterior del lóbulo superior derecho se identifica un nódulo sólido, de 19 mm de diámetro mayor, de bordes irregulares, con una calcificación puntiforme, presenta una pequeña imagen aérea periférica, se asocia a finas bandas retráctiles pleuroparenquimatosas. No se observan focos de condensación. Superficies pleurales y pericardio sin alteraciones. Corazón de tamaño normal. Grandes vasos mediastínicos de trayecto y calibre normales. El tronco de la arteria pulmonar mide 17 mm. Existen remanente tímico, y en su aspecto lateral izquierdo a la zona nodular de 15 mm (imagen 107). No se observan lesiones óseas de aspecto agresivo.

Impresión diagnóstica:
Nódulo pulmonar en lóbulo superior derecho, con una pequeña calcificación, de naturaleza indeterminada. Remanente tímico, con un área nodular que plantea posible timoma, se sugiere caracterizar con RM.